Hallazgos: Tráquea y bronquios principales permeables. Leve engrosamiento bronquial difuso. No se observan imágenes de condensación. Focos de opacidad en vidrio esmerilado asociado la presencia de pequeñas opacidades nodulares centrolobulillares en lóbulos superiores y bases pulmonares, con compromiso predominante en segmentos apicales y segmento posterior del lóbulo inferior izquierdo respectivamente. Pequeña imagen quística aislada en el segmento posterior del lóbulo superior derecho de 4 mm.. No se observan nódulos sospechosos. Algunos nódulos calcificados derechos, benignos. Pericardio sin alteraciones. No se observa derrame pleural. Grandes vasos mediastínicos de calibre y trayecto normales. Placas ateromatosas calcificadas en aorta y vasos supraaórticos. Corazón de tamaño normal. Calcificaciones en vasos coronarios izquierdos. No se observan adenopatías mediastínicas. Aumento de densidad en mediastino anterior, que puede corresponder a remanente de tejido tímico. Esqueleto torácico con disminución difusa de la densidad ósea. Hemangiomas en cuerpos vertebrales. Disminución de altura del cuerpo vertebral de T10 y de la plataforma superior de T12. Fracturas antiguas consolidadas de arcos costales anteriores bilaterales.
Impresión: Focos de vidrio esmerilado y opacidades nodulares centrolobulillares posiblemente están en contexto de un cuadro inflamatorio infeccioso. Ateromatosis aortocoronaria y de vasos supraaórticos.